Tomografía computada de tórax

Descripción de hallazgos:
Artefacto por movimiento respiratorio y cardíaco. Se logra adecuado contraste a nivel de arteria pulmonar y ramas segmentarias. Defectos de llene lineales en la ramas para el segmento basal lateral del lóbulo inferior izquierdo y para el lóbulo inferior izquierdo, compatibles con trombos. Arteria pulmonar a nivel de la bifurcación de calibre normal, mide 21 mm. Cámaras cardiacas de tamaño normal, sin desviación de septo y con relación VD/VI menor a 1. Calcificaciones del anillo mitral. Calcificaciones parietales aorticas. Árbol tráqueo-bronquial principal permeable. No se observa imágenes de condensación ni nódulos sospechosos. Atelectasias bibasales, con bronquios permeables. Derrame pleural laminar bilateral. No se observa linfonodos mediastínicos aumentados de tamaño. Calcificación tiroidea derecha. Lesión hipodensa polilobulada en el segmento hepático posterior, de aproximadamente 47 mm de diámetro, que puede corresponder a quiste.

Impresión diagnóstica:
Tromboembolismo pulmonar bilateral sin signos de sobrecarga ventricular derecha. Atelectasias bibasales y derrame pleural laminar bilateral. Ateromatosis aortica.